Informe de TC de tórax
Hallazgos: Se logra adecuado contraste a nivel de arteria pulmonar y ramas segmentarias. Se ha hecho más evidente un defecto de llene periférico que se inicia en el tronco de la arteria pulmonar, se continúa por la rama segmentaria derecha, continúando por el centro del vaso hacia la rama segmentaria para el lóbulo superior. No se observan defectos de llene para las ramas segmentarias izquierdas. Arteria pulmonar a nivel de la bifurcación de calibre aumentado, mide 33 mm. Restantes grandes vasos mediastínicos de trayecto y calibre normal. Cámaras cardiacas de tamaño normal. Árbol tráqueo-bronquial principal permeable. Traqueomegalia sin cambios, con divertículos traqueales de hasta 13 mm. Disminución de volumen del pulmón derecho con aumento de volumen del pulmón izquierdo sin cambios respecto a examen previo. Alteración de la arquitectura del parénquima pulmonar de ambos pulmones caracterizada por bronquiectasias quísticas que comprometen gran parte del pulmón derecho, parte del LII y en menor medida también en LSI. El parénquima correspondiente se muestra oligohemico. Manteniéndose la atenuación en mosaico difusa, en relación a las bronquiectasias. Múltiples nódulos centrolobulillares multifocales en pulmón izquierdo, adoptando aspecto de árbol en brote. No se observa derrame pleural ni linfonodos mediastínicos aumentados de tamaño. Esqueleto torácico sin lesiones traumáticas o destructivas
Impresión: Signos de tromboembolismo pulmonar crónico reagudizado. Traqueomegalia y bronquiectasias bilaterales, sin cambios respecto a examen previo. Signos de enfermedad de la vía aérea pequeña, de probable etiología inflamatorio infecciosa. El resto del examen no muestra otros hallazgos de relevancia que consignar.